Informe de TC de tórax
Hallazgos: Árbol traqueo-bronquial principal permeable. No se observa imágenes de condensación ni nódulos sospechosos. Superficie pleural y pericardio sin alteraciones. Corazón de tamaño normal. Grandes vasos mediastínicos de trayecto y calibre normales. No se observan linfonodos mediastínicos aumentados de tamaño. Esqueleto torácico sin lesiones traumáticas ni destructivas. Quiste hepático de 12 mm de diámetro en lóbulo derecho de aspecto simple.
Impresión: Examen sin hallazgos compatibles con enfermedad pulmonar difusa. Quiste hepático simple.